TOMOGRAFÍA COMPUTADA DE TÓRAX
HALLAZGOS: Árbol traqueobronquial principal permeable. No se observa foco de condensación. Nódulo sólido de 3 mm en el segmento apicoposterior del LSI (Imagen 117). Enfisema pulmonar paraseptal apical izquierdo leve. Tenues opacidades en vidrio esmerilado peribroncovasculares en los segmentos anterior y posterior del LSD. Bandas parenquimatosas bibasales. Superficies pleurales y pericardio sin alteraciones. Corazón de tamaño normal. Grandes vasos de trayecto y calibre normales. El tronco de la arteria pulmonar mide 23mm. Ateromatosis aórtica cálcica leve. Imagen vascular de 1.7 mm de diámetro, comunicando la arteria pulmonar con el arco aórtico. No se observa adenopatías. Esqueleto óseo torácico sin lesiones de aspecto traumático o infiltrativo. Pequeños nódulos hipodensos tiroideos derechos, con calcificaciones. Mastectomía parcial izquierda. Dos nódulos mamarios izquierdos calcificados, de hasta 8mm. Hernia hiatal por deslizamiento.
IMPRESIÓN: Vidrio esmerilado en el lóbulo superior derecho, inespecífico, pudiera ser de origen inflamatorio. Pequeño nódulo pulmonar en LSI de naturaleza indeterminada. Enfisema pulmonar leve. Hernia hiatal. Pequeños nódulos tiroideos. Fino ductus arterioso permeable.